TC de tórax

Hallazgos:
Árbol traqueo bronquial principal permeable. Pulmones adecuadamente insuflados, sin imágenes de condensación. En el segmento basal lateral izquierdo se observa un nódulo sólido de 7.5 mm que estaba presente en examen del año 2006 Bandas atelectásicas basales bilaterales subsegmentarias. Superficies pleurales y pericardio sin alteraciones. Corazón de tamaño normal. Grandes vasos mediastínicos de trayecto y calibre normales. No observo linfonodos mediastínicos aumentados de tamaño. Nódulo tiroideo derecho hipodenso, de 9 mm. Cambios degenerativos a nivel de esqueleto torácico.

Impresión:
Nódulo pulmonar de lóbulo inferior izquierdo, sin cambios según informe de TC previa.